HALLAZGOS: Tráquea y bronquios permeables, de calibre normal. Parénquima pulmonar sin focos de condensación. Persiste un nódulo con atenuación en vidrio esmerilado en el lóbulo superior derecho (imagen 57), sin cambios de morfología ni tamaño. No se observan otros nódulos. Enfisema pulmonar sin variaciones. Superficies pleurales normales, sin derrame. Corazón y grandes vasos sin cambios. Vía venosa con extremo en tronco braquiocefálico izquierdo. No se observan linfonodos hiliares o mediastínicos aumentados de tamaño. Hernia de Bochdalek con contenido adiposo. No se observan lesiones óseas.
IMPRESIÓN DIAGNÓSTICA: Nódulo subsólido del lóbulo superior derecho sin cambios. Enfisema pulmonar.